Tomografía computada de tórax

Antecedentes clínicos:
Falla respiratoria. Neumonía grave. Hemoptisis. Posible neoplasia pulmonar. Fibrosis pulmonar y enfisema.

Hallazgos:
Tráquea y bronquios permeables. Ocupación de bronquios en el LII. Enfisema pulmonar centrolobulillar y paraseptal moderado con bulas de hasta 20 mm. En la regiones basales se observan artefactos de movimiento que limitan la evaluación. Imagen reticulares que sugieren una enfermedad intersticial. Extensos focos de condensación pulmonar bilaterales, con broncograma aéreo y mayores en el pulmón izquierdo. No se observan nódulos sospechosos o evidentes masas pulmonares. Superficies pleurales normales. Aorta torácica y arteria pulmonar de calibre conservado. Defecto de llene en arteria para el segmento anterior del lóbulo superior derecho compatible con un trombo. Leve dilatación de arterias bronquiales, mayor en el lado izquierdo. Corazón de tamaño normal. La relación VD - VI es menor de 1. Linfonodos hiliares y mediastínicos aumentados de tamaño de hasta 15 mm.. Sonda enteral avanzada al fondo gástrico. Estructura ósea sin lesiones destructivas o infiltrativas. Vía venosa en vena cava superior.

Impresión:
Compatible con tromboembolismo pulmonar segmentario Focos de condensación pulmonar bilaterales mayor a izquierda. Ocupación bronquial en el lóbulo inferior izquierdo, posiblemente por secreciones o eventualmente contenido hemático. Adenopatías hiliares y mediastínicas. Enfisema pulmonar moderado y probable fibrosis.